Hallazgos:
Examen técnicamente adecuado, con buena opacificación de la arteria pulmonar y sus ramas. No se observan defectos de llene en el árbol arterial pulmonar compatibles con trombos. Tronco de la arteria pulmonar de 27 mm de diámetro. Cámaras cardiacas de tamaño conservado, con relación VD/VI menor a 1. El resto de los grandes vasos mediastínicos de calibre conservados. Mínimas placas de ateroma calcificadas aórticas. No se observan linfonodos mediastínicos aumentados de tamaño. No se observa derrame pleural ni pericárdico. Árbol traqueo-bronquial principal permeable. Múltiples opacidades en vidrio esmerilado, bilaterales, que compromete todos los lóbulos pulmonares, predominantemente periféricas, algunas de ellas nodulares, asociado a focos de condensación bilaterales predominantemente en lóbulos inferiores. En el esqueleto torácico no se observan lesiones óseas destructivas. Cambios degenerativos dorsales.

Impresión:
Examen sin evidencias de tromboembolismo pulmonar. Neumopatía multifocal, con hallazgos altamente sospechosos de neumonía por COVID-19. Mínima ateromatosis aórtica.